Informe de TC de tórax

Hallazgos:
Árbol traqueo-bronquial principal permeable. Incontables nódulos pulmonares bilaterales de distribución aleatoria, ninguno mayor a 5 mm, en el segmento basal anterior del lóbulo inferior derecho algunos están cavitados. Sin imágenes de condensación. Superficies pleurales y pericardio sin alteraciones. Corazón de tamaño normal. Placas calcificadas en arco aórtico y aorta descendente. Grandes vasos mediastínicos de trayecto y calibre normales. No se observan linfonodos mediastínicos aumentados de tamaño. Esqueleto torácico sin lesiones. Múltiples granulomas calcificados en bazo. Lesión focal hipodensa hepática de 16 mm en el segmento IV a, posiblemente quiste. Nódulo ovalado con densidad de tejido adiposo de 57 mm entre los músculos oblicuos del flanco izquierdo.

Impresión:
Nódulos pulmonares bilaterales que pudieran corresponder a implantes secundarios. Ateromatosis cálcica aórtica. Lesión de estirpe lipomatosa en la pared abdominal izquierda, posiblemente lipoma.